DESCRIPCIÓN DE HALLAZGOS:
Extenso neumomediastino. Árbol tráqueo-bronquial principal permeable. Tubo de traqueostomía a 21 mm de la carina. Pulmones bien insuflados. Persiste sin cambios el compromiso pulmonar difuso bilateral. Derrame pleural izquierdo laminar, de menor cuantía que en examen previo. Linfonodo hiliar izquierdo de 12 mm de diámetro, sin cambios. Corazón de tamaño conservado Grandes vasos mediastínicos de trayecto y calibre normal. Vía venosa central yugular derecha con extremo distal en aurícula derecha, sin cambios. Sonda esofágica avanzada hasta duodeno. Lesiones óseas sin cambios.

IMPRESIÓN:
Neumomedistino. Compromiso pulmonar difuso bilateral sin cambios.